INFORME DE TC DE TÓRAX

DESCRIPCIÓN DE HALLAZGOS:
Árbol tráqueo-bronquial principal permeable. Ha aparecido un engrosamiento pleuroparenquimatoso algo nodular, de 18 mm de longitud y 5 mm de grosor, en el segmento anterior del LSI. Los pequeños nódulos pulmonares del lóbulo medio y del lóbulo superior izquierdo no han variado de tamaño. No han aparecido nuevos nódulos. No se observa derrame pleural. Corazón de tamaño normal. Pericardio fino. Calcificaciones coronarias. Grandes vasos mediastínicos de trayecto y calibre conservado. Placas mixtas parietales aórticas y en troncos supraaórticos. Origen desde el arco aórtico de la arteria vertebral izquierda como variante. No se observa linfonodos mediastínicos ni hiliares aumentados de tamaño. Leve ginecomastia bilateral sin cambios. No se observa lesiones óseas de aspecto agresivo.

IMPRESIÓN DIAGNÓSTICA:
Aparición de engrosamiento pleuroparenquimatoso focal en LSI, indeterminado. Pequeños nódulos pulmonares bilaterales estables. Ateromatosis aortocoronaria y supraaórtica.